Informe de TC de tórax
Hallazgos: Tráquea y bronquios principales permeables, de calibre y trayecto normales. Pequeños vasos mediastínicos de calibre y trayecto normal. La aorta ascendente mide 24 mm, la aorta descendente mide 21 mm. El tronco de la arteria pulmonar mide 21 mm. No se observa linfonodos mediastínicos aumentados de tamaño. Corazón de tamaño normal. No se observa derrame pericárdico. No se observa derrame pleural ni neumotórax. Banda atelectásicas subsegmentarias en el lóbulo superior derecho, lóbulo superior izquierdo y ambas bases. En ambos pulmones se observa algunos nodulos pequeños aislados, no mayores de 2 a 3 mm de diámetro.
Impresión: Pequeños nódulos pulmonares bilaterales, de carácter indeterminado. Si existen factores de riesgo, las guias de manejo sugieren control en un plazo no menor a un año. Bandas atelectásicas subsegmentarias bilaterales.